Informe de TC de tórax
Hallazgos: Adecuado contraste de la arteria pulmonar y sus ramas principales. Artefacto por movimiento cardíaco. No se observa defectos de llene sugerentes de trombos. Tronco arterial pulmonar de calibre normal. Corazón de tamaño normal. No se observa derrame pericárdico. Aorta torácica permeable de calibre conservado. Derrame pleural laminar izquierdo. No se observa adenopatías mediastínicas. Sonda enteral avanzada a abdomen. Catéter yugular derecho con extremo distal en vena cava superior. Vía aérea principal permeable. Tubo traqueal bien posicionado. Atelectasias subsegmentarias bibasales. No se observa focos de condensación. Esqueleto torácico sin lesiones infiltrativas.
Impresión: Sin evidencia de tromboembolismo pulmonar. Atelectasias bibasales.